Informe de TC de tórax

Descripción de hallazgos:
Árbol traqueo bronquial principal permeable. Vasos mediastínicos sin alteraciones. No se observa masas ni linfonodos mediastínicos aumentados de tamaño. Cámaras cardiacas de tamaño normal. Insuflación pulmonar adecuada. No se observa foco de condensación. Nódulo de 5 mm de diámetro en el lóbulo medio, adosado a la superficie pleural. Nódulo periférico de 5,7 mm de diámetro en el segmento basal anterior del lóbulo inferior derecho. Nódulo periférico de 4 mm de diámetro en el segmento superior del lóbulo inferior izquierdo. Nódulo periférico adosado a la pleura de 3 mm de diámetro en el segmento ápico posterior del lóbulo superior izquierdo.

Impresión diagnóstica:
Pequeños nódulos pulmonares de naturaleza indeterminada.